TC DE TÓRAX

DESCRIPCIÓN DE HALLAZGOS:
Vía aérea principal permeable. No se observa imágenes de condensación ni nódulos sospechosos. Superficies pleurales y pericardio sin alteraciones. Corazón de tamaño levemente aumentado, por leve dilatación ventricular derecha. Placas cálcicas en vasos coronarios. Grandes vasos mediastínicos permeables, de trayecto y calibre normales. Ateromatosis cálcica de aorta y vasos supraaórticos. Esqueleto torácico sin lesiones traumáticas ni infiltrativas evidentes. Nódulos tiroideos bilaterales, el mayor a derecha mide 21 x 13 mm.

IMPRESIÓN:
Examen sin evidencia de diseminación torácica de primario conocido. Nódulos tiroideos bilaterales. Ateromatosis aortocoronaria y de vasos supraaórticos. Cardiomegalia leve.